HALLAZGOS:
Estudio no gatillado por arritmia y taquicardia. Aorta torácica de calibre normal, sin flap de disección. Presenta extensas placas ateromatosas mixtas, de superficie irregular, especialmente a nivel del arco y aorta descendente. La raíz aórtica impresiona de calibre conservado. Origen de los troncos supraaórticos, tronco celiaco, arteria mesentérica superior y arterias renales permeables. Tronco de la arteria pulmonar de calibre normal. Corazón de tamaño conservado, con calcificaciones en arterias coronarias. Linfonodos supraclaviculares izquierdos y subcarinales de hasta 11 mm. Linfonodos hiliares bilaterales, de hasta 12 mm a derecha. Vía aérea principal permeable. Pequeña traqueocele posterolateral derecho. No se observan focos de condensación. Enfisema paraseptal y centrolobulillar bilateral. Algunas bronquioelectasias por tracción en língula y lóbulos inferiores. Cisura mayor incompleta a izquierda. Algunos nódulos pulmonares bilaterales, los mayores de 8 mm en el segmento lingular inferior y superior del lóbulo inferior izquierdo. No se observa derrame pleural ni neumotórax. Pequeños focos de engrosamiento pleural apical bilateral. Hernia diafragmática posterior derecha con contenido adiposo. Imágenes quísticas renales bilaterales, la mayor a derecha de 31 mm. Lesión lítica con componente de partes blandas, que compromete gran parte del 6º cuerpo vertebral dorsal.

IMPRESIÓN DIAGNÓSTICA:
Examen sin evidencias de síndrome aórtico agudo. Lesión lítica con masa de partes blandas en cuerpo vertebral T6, de aspecto neoplásico. Adenopatías hiliares, supraclaviculares y mediastínicas. Ateromatosis cálcica aórtica extensa, con placas de aspecto vulnerable en arco y aorta descendente. Enfisema pulmonar, con algunos signos de fibrosis en lóbulos inferiores. Nódulos pulmonares bilaterales de naturaleza indeterminada.